INFORME DE TC DE TÓRAX
DESCRIPCIÓN DE HALLAZGOS: Árbol traqueo-bronquial principal permeable. No se observa focos de condensación ni nódulos sospechosos. Superficie pleural y pericardio sin alteraciones. Corazón de tamaño normal. Grandes vasos mediastínicos de trayecto y calibre conservados. No se visualizan adenopatías hiliares ni mediastínicas. Esqueleto torácico sin evidencia de lesiones óseas traumáticas ni destructivas. Pequeña hernia hiatal, sin cambios.
IMPRESIÓN: Examen sin evidencia de diseminación intratorácica de primario conocido.